TOMOGRAFÍA COMPUTADA DE TÓRAX

HALLAZGOS:
Adecuada opacificación de la arteria pulmonar y de sus ramas. No se reconocen defectos de llene sugerentes de trombos en la arteria pulmonar ni en sus ramas. Ya no se identifica el defecto de llenado central de la arteria subsegmentaria para el segmento basal anterior derecho. No se identifican signos de sobrecarga ventricular derecha. Corazón de tamaño normal, con relación VD / VI < 1. Grandes vasos mediastínicos de calibre y trayecto normal. Tronco de la arteria pulmonar mide 26 mm de diámetro. Leve ateromatosis aórtica No se observa derrame pleural ni pericárdico. No se identifican linfonodos mediastínicos ni hiliares mayores de 10 mm. Tráquea y bronquios principales permeables. Resolución casi completa de las opacidades en vidrio esmerilado bilateral, parcheada y que comprometían todos los lóbulos pulmonares y resolución completa de las condensaciones pulmonares. Se ha desarrollado bandas parenquimatosas pulmonares subpleurales bilaterales asociada a engrosamiento reticular liso, probablemente secundario a evolución de neumopatía por CoVID- 19. No se identifican nódulos pulmonares mayores de 5 mm de diámetro. Esqueleto tóracico sin lesiones traumáticas ni destructivas. Se han retirado el tubo endotraqueal y el catéter venoso central derecho de inserción periférica.

IMPRESIÓN:
Examen sin evidencias de tromboembolismo pulmonar. Ya no se identifica el defecto de llene subsegmentario de la arteria para segmento basal anterior derecho. Resolución completa de condensaciones pulmonares. Persisten escasas opacidades en vidrio esmerilado bilateral, con resolución casi completa de éstas respecto a examen previo. Desarrollo de múltiples bandas parenquimatosas subpleurales bilaterales asociadas a leve engrosamiento reticular liso, probablemente secundario a evolución de neumopatía por CoVID- 19. Resto del estudio sin cambios significativos.